Informe de TC de tórax

Hallazgos:
Árbol traqueo-bronquial principal permeable. Sin imágenes de condensación. Dos nódulos de hasta 3 mm en el segmento superior del LSI (imágenes 129, 145) (Nódulo de la imagen 129 sin cambios. Nódulo de la imagen 145 (no comparable). Dos nódulos sólidos de 3 y 4 mm en los segmentos basal posterior y basal lateral del LII (imágenes 169 y 180, serie 1) (No comparables). Otros tres nódulos de 3 mm en el segmento anterior del LSD (imágenes 93, 100 y 108), sin cambios significativos. Superficies pleurales y pericardio sin alteraciones. Corazón de tamaño normal. Grandes vasos mediastínicos de trayecto y calibre normales. No se observa linfonodos mediastínicos aumentados de tamaño. Esqueleto torácico sin lesiones destructivas ni infiltrativas evidentes.

Impresión:
Nódulos pulmonares bilaterales inespecíficos. Los nódulos comparables con estudio anterior no presentan variaciones.